Informe de TC de tórax

Hallazgos:
Vía aérea principal permeable. No se observan focos de condensación. Opacidad pulmonar focal en vidrio esmerilado en la periferia del segmento apical del lóbulo superior derecho, sin variaciones. Extenso enfisema pulmonar paraseptal y centro-lobulillar, con bulas en los lóbulos superiores. Opacidades reticulares, nodulares mal delimitadas y en vidrio esmerilado de predominio peribroncovascular en los lóbulos inferiores y en lóbulo medio, que no estaban presentes en estudio previo. No se observa derrame pleural ni neumotórax. Corazón y grandes vasos sin cambios. Persisten dos adenopatías mediastínicas paratraqueales inferiores derechas, ovaladas, de leve mayor tamaño que en estudio anterior. La mayor de ellas mide 22 mm. No presentan calcificaciones ni focos de necrosis. No hay otras adenopatías en el mediastino o hiliares. Quistes renales izquierdos de hasta 36 mm.

Impresión:
Adenopatías mediastínicas paratraqueales inferiores derechas de leve mayor tamaño que en estudio previo. Enfisema pulmonar con bulas en las regiones superiores. Opacidad pulmonar focal en el lóbulo superior derecho, sin cambios. Opacidades nodulares y en vidrio esmerilado peribronquial bilateral en lóbulos inferiores y en el lóbulo medio de aspecto inflamatorio,